Hallazgos:
Grandes vasos mediastínicos de trayecto y calibre normal. Defectos de llene compatibles con trombos en tronco anterior de la rama derecha, rama interlobar y ramas segmentarias basales del lobulo inferior derecho. A izquierda se observa defectos en rama segmentaria anterior del lobulo superior, lingular, interlobar y segmentarias basales del lobulo inferior. Corazón de tamaño normal. Foco de condensación periférico y áreas de vidrio esmerilado en el segmento basal posterior del lobulo inferior derecho, posiblemente foco hemorrágico secundario al tromboembolismo pulmonar. . No se observa derrame pleural. No se observa linfonodos mediastínicos aumentados de tamaño. Árbol tráqueo-bronquial principal permeable.

Impresión:
Tromboembolismo pulmonar. Foco de condensación en el lobulo inferior derecho.